Tomografía computada de tórax

Descripción de hallazgos:
Artefacto por movimiento respiratorio. Buena opacificación de la arteria pulmonar y ramas segmentarias. No se observa defectos de llene sugerentes de trombos. Arteria pulmonar a nivel de la bifurcación de calibre normal, mide 28 mm. Cámaras cardiacas de tamaño normal, con relación VD/VI menor a 1. Árbol tráqueo-bronquial principal permeable. Ateromatosis cálcica aortica y de vasos coronarios. No han aparecido imágenes de condensación. Leve aumento bilateral del derrame pleural, actualmente moderado a izquierda y leve a derecha, sin embargo este último muestra signos de loculación. Atelectasias subsegmentarias derechas y del lóbulo inferior izquierdo. No se observa linfonodos mediastínicos aumentados de tamaño. Persiste ascenso del hemidiafragma izquierdo. Vía venosa subclavia derecha con extremo distal insinuado en aurícula derecha. Nódulo tiroideo ístmico de 11 mm.

Impresión:
Examen sin evidencias de tromboembolismo pulmonar. Leve aumento bilateral del derrame pleural, a derecha con signos de loculación. Atelectasia del lóbulo inferior izquierdo. Resto del examen no muestra cambios significativos.